TC de tórax

Hallazgos:
Aorta torácica de calibre y trayecto normales. Las medidas de la aorta: SEGMENTO CALIBRE (mm) Anillo valvular 27 Porción sinusal 34 Unión sinotubular 29 Aorta ascendente proximal 32 Aorta ascendente distal 33 Arco aórtico transverso 29 Arco aórtico distal 30 Istmo 28 Aorta descendente 29 Aorta ascendente sin alteraciones parietales. Engrosamiento parietal concéntrico de la aorta torácica descendente, predominantemente de su segmento más distal, asociado a realce progresivo en fases sucesivas que traduce cambios inflamatorios a este nivel. No se identifican segmentos estenóticos ni dilataciones aneurismáticas aórticas. Engrosamiento parietal difuso, asociado a realce parietal y discretos cambios inflamatorios del tejido adiposo adyacente de ambas arterias subclavias que determinan leve estenosis a nivel de sus tercios proximal y medio. En tercio distal de ambas arterias subclavias muestra estenosis severa, al igual que en las arterias axilares, donde incluso a izquierda no se observa flujo en algunos segmentos lo que podría traducir oclusión. La porción visible de las arterias carótidas comunes, y subclavias se ven permeable sin alteraciones parietales. El tronco de la arteria pulmonar mide 26 mm. Corazón de tamaño normal No se observa derrame pleural. Pericardio sin alteraciones. No se observa linfonodos mediastínicos aumentados de tamaño. Arbol traqueo bronquial principal permeable. No se observan focos de condensación ni nódulos mayores de 4 mm. Esqueleto torácico sin lesiones oseas traumáticas ni destructivas evidentes.

Impresión diagnóstica:
Signos de aortitis en relación a su segmento descendente distal. Cambios inflamatorios parietales de ambas arterias subclavias asociada a estenosis, significativa a nivel de arterias axilares, inclusive con área de oclusión a izquierda.